Hallazgos: Artefactos de movimiento. Masa pulmonar en el lóbulo superior perihiliar derecha mal delimitada, de 68 x 46 mm de diámetro mayor que oblitera los bronquios para los segmentos anterior y posterior del lóbulo superior derecho, con atelectasia secundaria de estos segmentos. Además se observa engrosamiento nodular intersticial sugerente de linfangitis carcinomatosa en el lóbulo superior derecho. Resto del árbol tráqueo-bronquial principal permeable. Derrame pleural leve-moderado a derecha y leve a izquierda. Linfonodos mediastínicos aumentados de tamaño de hasta 17 mm. También de observan adenopatías perihiliares, cervicales y retroperitoneales. Corazón de tamaño normal. Grandes vasos mediastínicos de trayecto normales. Dilatación aneurismática de la aorta abdominal, mide 34 mm de diámetro. Esqueleto torácico sin lesiones. Incidentalmente se observa hígado de bordes nodulares, con lesiones hipodensas mal delimitadas.
Impresión diagnóstica: Masa pulmonar del lóbulo superior derecho de aspecto neoplásico asociada a linfangitis carcinomatosa, atelectasia parcial de lóbulo superior derecho, adenopatías mediastínicas, perihiliares, cervicales, retroperitoneales y posibles implantes secundarios en hígado en este estudio no contrastado. Derrame pleural bilateral, mayor a derecha. Aneurisma aorta abdominal.